Antecedentes clínicos: Cáncer de colon. Se cuenta con examen de febrero de 1018.
Descripción de hallazgos: Vía aérea principal permeable. Divertículo traqueal posterolateral derecho. No se observa focos de condensación ni nódulos pulmonares. Leve enfisema pulmonar. No se identifica derrame pleural. Grandes vasos mediastínicos permeables y de calibre conservado, con algunas placas de ateroma parietales aórticas y en el origen de los troncos supraaórticos. Corazón de tamaño conservado, no se observa derrame pericárdico. No se observa adenopatías mediastínicas. Reservorio de quimioterapia subcutáneo pectoral derecho, con extremo distal de catéter en aurícula derecha. No se observa lesiones óseas destructivas. Pequeña hernia diafragmática posterior derecha con contenido adiposo.
Impresión: Sin evidencia de diseminación secundaria. Leve enfisema pulmonar. Ateromatosis aórtica.